HALLAZGOS: Examen técnicamente adecuado, con buena opacificación de la arteria pulmonar y sus ramas. No se observan defectos de llene en el árbol arterial pulmonar compatibles con trombos. Tronco de la arteria pulmonar de 33 mm de diámetro. Cámaras cardiacas de tamaño conservado, con relación VD/VI < 1. Aorta torácica de calibre y trayecto conservado. Calcificaciones parietales en aorta y arteria coronaria izquierda. No se observan linfonodos mediastínicos mayores de 10mm. Derrame pleural derecho leve sin signos de loculación. Irregularidad y engrosamiento de la superficie pleural adyacente al 7° arco costal posterior izquierdo, donde se identifica una lesión lítica con componente de partes blandas que expande y destruye la cortical ósea. Múltiples lesiones óseas líticas en esqueleto axial y periférico torácico, destacando el hundimiento de algunas plataformas vertebrales dorsales bajas y la lesión expansiva del 7° arco costal posterior izquierdo ya descrita. Calcificación en el aspecto anterior del pericardio. Árbol traqueo-bronquial principal permeable con leve engrosamiento bronquial. Pulmones parcialmente insuflados, con finas bandas atelectásicas basales. No se observan imágenes de condensación. Opacidad difusa en vidrio esmerilado asociada engrosamiento septal del intersticio axial y periférico. Se identifican algunos nódulos pulmonares de hasta 4 mm. Leve enfisema centrolobulillar y paraseptal. Elementos de fijación en cuerpos vertebrales cervicales inferiores y dorsales superiores.
IMPRESIÓN DIAGNÓSTICA: Examen sin evidencias de tromboembolismo pulmonar. Signos de edema pulmonar intersticial. Dilatación de la arteria pulmonar. Leve enfisema pulmonar. Leve derrame pulmonar derecho. Lesiones óseas líticas concordante con el antecedente de mieloma.